TC de tórax
Hallazgos: Árbol tráqueo bronquial principal permeable. Discreto engrosamiento de las paredes bronquiales. Bronquiectasias aisladas en el segmento ápico posterior del lóbulo superior izquierdo. Atelectasias subsegmentarias en el segmento lateral del lóbulo medio. Leve enfisema centro-lobulillar. Patrón en mosaico que se acentúa en las fases espirativas con criteriors de atrapamiento aéreo en los lóbulos inferiores. No se observan focos de condensación. Focos de aumento atenuación en vidrio esmerilado en el lóbulo superior izquierdo y segmento superior del lóbulo inferior. Nódulo 4 mm en el lóbulo inferior izquierdo (imagen 195. Nódulo de 2 - 3 mm en el lóbulo medio (imagen 211). Leve derrame pleural laminar bilateral mayor a derecha. Corazón levemente aumentado de tamaño. No se observa derrame pericárdico. Tronco de la arteria pulmonar mide 29 mm. de diámetro y la aorta ascendente en el mismo nivel mide 39 mm. Tortuosidad de la aorta descendente. Ateromatosis cálcica a nivel de la raíz de la aorta, troncos supraaórticos arteria descendente anterior, circunfleja. No se observan linfonodos mediastínicos ni supraclaviculares aumentados de tamaño. Secuelas de fracturas antiguas bilaterales.
Impresión: Pequeños nódulos pulmonares inespecíficos. Leve enfisema pulmonar. Bronquiectasias aisladas en el lóbulo superior izquierdo y signos de atrapamiento aéreo en los lóbulos inferiores. Focos de vidrio esmerilado en el lóbulo superior izquierdo, de aspecto inflamatorio. Leve derrame pleural bilateral mayor a derecha. Ateromatosis aorto-coronaria y de los vasos supraaórticos.